Informe de TC de tórax

Antecedentes clínicos:
Sospecha de tromboembolismo pulmonar.

Hallazgos:
Adecuado contraste de la arteria pulmonar y sus ramas. No se observa defectos de llene sugerentes de trombos. Tronco arterial pulmonar de calibre normal. Corazón de tamaño normal, no se observa derrame pericárdico. Aorta torácica permeable y de calibre normal. No se observa adenopatías. Superficie pleural lisa, sin derrame. Vía aérea principal permeable. No se observa condensaciones ni nódulos sospechosos. Esqueleto torácico sin lesiones destructivas.

Impresión:
Sin evidencia de tromboembolismo pulmonar.